Informe de TC de tórax
Hallazgos: Tráquea y bronquios principales permeables. Ascenso diafragmático anterior izquierdo. Han aparecido pequeños focos de vidrio esmerilado bilaterales, mayor en los lóbulos superiores, inespecíficos. Atelectasias segmentarias de ambos lóbulos inferiores y subsegmentaria del lóbulo medio. Derrame pleural derecho leve y laminar izquierdo. Mínimo neumotórax derecho. No se observa derrame pericárdico. Defecto diafragmático posterior derecho, con contenido adiposo. Corazón de tamaño normal. Grandes vasos mediastínicos permeables de calibre conservado. Catéter venoso epicutáneo derecho con extremo distal en vena cava superior. Adenopatía paratraqueal superior derecha. Linfonodos hiliares izquierdos aumentados de tamaño, sin cambios. Ya no se identifican enfisema mediastínico. Placas y tornillos de osteosíntesis en clavícula izquierda, adecuadamente alineada. Fracturas costales múltiples bilaterales. No se observan lesiones óseas nuevas. Regresión del enfisema de partes blandas.
Impresión: Mínimo neumotórax derecho. Derrame pleural leve derecha y laminar izquierdo. Regresión del enfisema de partes blandas y mediastínico. Pequeños focos de vidrio esmerilado parcheados inespecíficos. Ganglios hiliares izquierdos aumentados de tamaño, sin cambios. Fracturas costales bilaterales.